Tomografía computada de tórax
Hallazgos: Árbol tráqueo-bronquial principal permeable. Grandes vasos mediastínicos de trayecto y calibre normal. Placas de ateroma calcificados aórticos. Pulmones bien insuflados, sin imágenes de condensación. En el segmento inferior de la língula, se observa bandas atelectásicas subsegmentarias, asociado a engrosamiento septal y bronquiectasias. Escaso enfisema centrolobulillar y paraseptal derecho. Nódulo sólido en segmento lateral del LID de 3mm., sin cambios con respecto a estudio previo. No se observa derrame pleural. En región paravertebral derecha, a nivel T10, se observa una lesión quística, ovalada, de bordes bien definidos, de 39 x 20 x 55mm Cambios postquirúrgicos de esofagectomía con ascenso gástrico retroesternal. No se observa linfonodos mediastínicos aumentados de tamaño. Corazón aumentado de tamaño de predominio atrio derecho.
Impresión: Cambios de aspecto cicatricial en segmento inferior de la língula. Nódulo pulmonar sin cambios con respecto a examen de abril del 2011. Lesión quística apravetebral derecha, que podría corresponder a un linfocele. Cardiomegalia de predominio atrio derecho. Ateriomatosis aórtica.